Informe de TC de tórax

Descripción de hallazgos:
Árbol tráqueo-bronquial principal permeable. Grandes vasos mediastínicos de trayecto y calibre normal. Aorta ascendente mide 36 mm, descendente 27 mm y tronco de la arteria pulmonar 31 mm a nivel de su bifurcación. Ateromatosis cálcica aórtica en cayado y porción descendente. Pulmones bien insuflados, sin imágenes de condensación ni nódulos. Atelectasia subsegmentaria basal derecha, en relación a lobulación diafragmática. No se observa derrame pleural. No se observa linfonodos mediastínicos aumentados de tamaño. Corazón de tamaño aumentado, a expensas del ventrículo izquierdo. Leve cantidad de líquido pericárdico. Tiroides aumentada de tamaño a expensas del lóbulo izquierdo, el cual presenta un nódulo homogéneo de 1 cm. Cambios degenerativos en columna dorsal.

Impresión:
Cardiomegalia. Aumento de calibre del tronco de la arteria pulmonar. Atelectasia subsegmentaria basal derecha. Ateromatosis cálcica aórtica. Nódulo tiroídeo izquierdo. Cambios degenerativos en columna dorsal.